Tomografía computada de tórax

Hallazgos:
Árbol traqueo-bronquial principal permeable. No se identifica focos de condensación ni nódulos de carácter sospechoso. Bandas atelectásicas en el lóbulo medio, língula y en los segmentos basales de los lóbulos inferiores. Leve enfisema paraseptal de predominio a derecha. Engrosamiento septal liso bilateral, asociado a tenue vidrio esmerilado, también mayor a derecha. Moderado derrame pleural derecho. Pericardio sin alteraciones. Corazón de tamaño aumentado , con secuelas de infarto en la región apical del VI. Grandes vasos mediastínicos de calibre y trayecto normales. Placas de ateromas calcificadas aórticas, en el origen de los vasos supraaórticos y en arterias coronarias. Linfonodos paratraqueales inferiores bilaterales y subcarinales de hasta 11 mm. Esqueleto torácico sin lesiones traumáticas ni infiltrativas evidentes. Desfibrilador implantado en la pared torácica superior izquierda con electrodos en orejuela derecha y VD.

Impresión diagnóstica:
Moderado derrame pleural derecho. Cardiomegalia, con secuelas isquémicas apicales en el VI. Algunos signos de edema pulmonar. Ateromatosis aorto-coronaria. Leve enfisema pulmonar.